Informe de TC de tórax

Hallazgos:
Se observa disminución significativa del lúmen de la traquea que se ubica a 5.4 cm, de la carina, de 25 mm de longitud, con un diámetro de 10 x 4 mm en la zona más estrecha. No se observan cambios inflamatorios, lo que sugiere que corresponde a una estenosis cicatricial. El resto del árbol traqueobronquial es de calibre normal. Pulmones bien insuflados, sin imágenes de condensación ni nódulos. Grandes vasos mediastínicos de trayecto y calibre normal. Calcificaciones parietales a nivel de aorta descendente. No se observa derrame pleural. No se observa linfonodos mediastínicos aumentados de tamaño. Corazón de tamaño normal. Pequeña hernia hiatal por deslizamiento. A nivel de esófago distal se observan imágenes tubulares, serpinginosas compatibles con varices esofágicas. Signos de daño hepático crónico e hipertensión portal.

Impresión:
Estenosis traqueal cicatricial. Hernia hiatal y varices esofágicas. Signos de daño hepático crónico e hipertensión portal.